INFORME DE TC DE TÓRAX
DESCRIPCIÓN DE HALLAZGOS: Tráquea y bronquios: permeables, sin alteraciones. Parénquima: no se observan focos de condensación, ni nódulos sospechosos. Pleura: pequeños engrosamientos basales derechos inespecíficos. No se observa derrame pleural ni neumotórax. Corazón y pericardio: de tamaño normal, no se observa derrame pericárdico. Vasos mediastínicos: de calibre y trayecto conservado. La arteria pulmonar mide 24 mm. Esófago: normal. Linfonodos mediastínicos: de tamaño normal. Estructura ósea: espondilosis dorsal. Pared torácica: sin alteraciones.
IMPRESIÓN: Sin evidencia de diseminación torácica.